TC de tórax
Hallazgos: Tráquea y bronquios permeables, de calibre normal. Parénquima pulmonar de estructura conservada. No se observan focos de condensación ni nódulos sospechosos. Superficies pleural normales, sin derrame. Grandes vasos de trayecto y calibre conservado. Corazón de tamaño normal. Persiste leve cantidad de líquido pericárdico. Linfonodos hiliares y mediastínicos de tamaño normal. No se identifican lesiones óseas destructivas.
Impresión: Examen sin hallazgos sugerentes de diseminación secundaria en el tórax.